Informe de TC de tórax
Hallazgos: Árbol tráqueo-bronquial principal permeable. Pulmones bien insuflados. En el segmento apical del LSD, se observa disminución de volumen focal, banda parenquimatosa y opacidad nodular parcialmente calcificada, de aspecto cicatricial. Grandes vasos mediastínicos de trayecto y calibre normal. CVC subclavio izquierdo, con extremo distal en vena cava superior. Moderado derrame pleural izquierdo, No se identifica realce pleural. No se observa linfonodos mediastínicos aumentados de tamaño. Corazón de tamaño normal. Dilatación de la vía biliar intra y extrahepática. Líquido libre intraabdominal.
Impresión: Cicatriz parenquimatosa en el LSD. Leve derrame pleural izquierdo.